INFORME DE TC DE TÓRAX
DESCRIPCIÓN DE HALLAZGOS: Árbol traqueo-bronquial principal permeable. Signos de lobectomía superior derecha. Moderado enfisema centrolobulillar y paraseptal de predominio hacia los ápices. Nódulo de 20 mm de bordes espiculados en el segmento superior de la língula, de mayor tamaño respecto a examen previo. Atelectasias subsegmentarias bibasales. No se observa derrame pleural. Engrosamiento pleural bilateral asociado a calcificaciones a izquierda, sin cambios. Corazón de tamaño normal. Pericardio sin alteraciones. Grandes vasos mediastínicos de trayecto y calibre normales. Ateromatosis cálcica aórtica. No se observan linfonodos mediastínicos aumentados de tamaño. Esqueleto torácico sin lesiones traumáticas ni infiltrativas evidentes.
IMPRESIÓN: Nódulo pulmonar izquierdo de aspecto sospechoso. Enfisema pulmonar moderado. Ateromatosis cálcica aórtica.